Hallazgos:
Vía aérea principal permeable, con algunas secreciones en el lumen de la traquea. Condensación y atelectasia parcial de los lóbulos inferiores, mayor a izquierda. Opacidades de relleno alveolar peribroncovasculares en el lóbulo inferior derecho, y en menor medida en el segmento posterior del lóbulo superior derecho. Tenues opacidades reticulares pulmonares bilaterales periféricas, asociadas a escasas bronquioelectasias por tracción. No se observan nódulos pulmonares sospechosos. Leve derrame pleural bilateral. Grandes vasos mediastínicos de calibre conservado. Corazón de tamaño conservado. Linfonodos mediastínicos menores de 10 mm. Sonda enteral con extremo infradiafragmático. Catéter yugular interno derecho con extremo en tronco venoso braquiocefálico derecho. Mínimo neumoperitoneo. Leve cantidad de líquido libre peritoneal.

Impresión:
Condensación y atelectasia parcial de los lóbulos inferiores. Opacidades de relleno alveolar pulmonares derechas, posiblemente de naturaleza inflamatoria- infecciosa. Leve derrame pleural bilateral. Algunos signos de enfermedad pulmonar difusa.